TOMOGRAFÍA COMPUTADA DE TÓRAX
DESCRIPCIÓN DE HALLAZGOS: Arbol tráqueo bronquial principal permeable. Leve engrosamiento de las paredes bronquiales. No observo focos de condensación. Cuatro pequeños nódulos pulmonares de 3 mm en los segmentos lateral del lóbulo medio (imagen 105), basal lateral del lóbulo inferior izquierdo (imagen 128) y basal posterior del lóbulo inferior izquierdo (imágenes 129 y 105). Pequeño nódulo paracisural en el lóbulo inferior derecho, posiblemente linfonodo intrapulmonar. Superficie pleural sin alteraciones. Corazón aumentado de tamaño a expensas de cavidades derechas. Leve derrame pericárdico. Grandes vasos mediastínicos de calibre y trayecto conservado. Tronco arterial pulmonar mide 27 mm. No se observa linfonodos mediastínicos mayor a 10 mm. Esqueleto torácico sin lesiones traumáticas ni infiltrativas evidentes. Incipiente espondilosis dorsal.
IMPRESIÓN: Leve derrame pericárdico. Cardiomegalia a expensas de cavidades derechas. Pequeños nódulos pulmonares de naturaleza indeterminada